TC de tórax
Hallazgos: Árbol traqueo bronquial principal permeable. No se observan focos de condensación. En el lóbulo inferior derecho se observan dos pequeños nódulos poligonales subpleurales de bordes bien definidos, el mayor de ellos de 5 mm (imagen 181). En el segmento posterior del lóbulo superior derecho se observa otro nódulo de similares características que mide 4 mm (imagen 79). Superficie pleural sin alteraciones. Corazón de tamaño normal. Placas de ateromas calcificadas aórticas y de arterias coronarias. Grandes vasos mediastínicos de calibre y trayecto normal. No se observa linfonodos mediastínicos aumentados de tamaño. Esqueleto torácico sin lesiones traumáticas ni infiltrativas evidentes. Nódulo calcificado de 12 mm en lóbulo tiroideo izquierdo.
Impresión diagnóstica: Nódulos pulmonares derechos, con características de linfonodos intrapulmonares típicos. Ateromatosis cálcica aórtica y de arterias coronarias. Nódulo calcificado tiroideo izquierdo. En el presente estudio no se visualiza adenopatía supraclavicular, se sugiere estudio complementario con ultrasonido.